TC de tórax

Hallazgos:
Árbol traqueo-bronquial principal permeable. No se observa focos de condensación. Nódulo solido de 8 mm en el segmento apical del lóbulo superior derecho (imagen 41). Mínimo retículo y engrosamiento septal subpleural en lóbulo medio, língula y segmentos basales anteriores de los lóbulos inferiores. Nódulo calcificado de 4 mm en la superficie pleural del segmento anterior del lóbulo superior izquierdo, inespecífico. Resto de la superficie pleural y pericardio sin alteraciones. Corazón de tamaño normal. El tronco de la arteria pulmonar mide 26 mm. Calcificaciones en arterias coronarias. Vasos mediastinicos de calibre normal. Ateromatosis parcialmente calcificadas aortica y de algunos vasos supraaórticos. Linfonodo retrotraqueal de 8 mm. Cambios degenerativos dorsales. Lesión ósea en el octavo cuerpo vertebral dorsal de bordes escleróticos, de densidad adiposa, de aspecto no agresivo, que mide 12 mm. Secuelas de fractura de arco costales anteriores derechos. En cortes inferiores de abdomen se observa vía biliar dilatada hasta 10 mm a nivel del colédoco, afinándose hacia distal.

Impresión diagnóstica:
Nódulo sólido del lóbulo superior derecho, de naturaleza indeterminada. Se sugiere controlar en 6 a 12 meses. Mínimo cambios fibróticos pulmonares bilaterales. Pequeña adenopatía retrotraqueal, inespecífica. Ateromatosis aortocoronaria.